TC de tórax

Descripción de hallazgos:
Árbol tráqueo-bronquial principal permeable. Grandes vasos mediastínicos de trayecto y calibre normal. Pulmones bien insuflados, sin sombras de condensación. Pequeño nódulo pulmonar de 4 mm en segmento basal lateral izquierdo, de naturaleza indeterminada. Algunos fenómenos hipoventilatorios en base izquierda. No se observa derrame pleural. No se observa linfonodos mediastínicos aumentados de tamaño. Corazón de tamaño normal. En region supraesternal de mayor cuantia a izquierda, algunas burbujas aereas en planos musculares profundos. En apex derecho un tenue aumento de la densidad determinando un area de viderio esmerilado, con pequena burbuja aerea que pudiera estar en espacio pleural o pulmonar.

Impresión:
Enfisema en plano muscular supraesternal de escasa cuantia asociado a muy pequena area en lóbulo superior derecho adyacente a pared costal anterior que pudiera ser determinada por un pequeño foco de contusión parenquimatosa (correlacionar con antecedente) Pequeño nódulo pulmonar de segmento basal lateral izquierdo, de naturaleza indeterminada